Informe de TC de tórax

Hallazgos:
La válvula aórtica de morfología tricúspide y aspecto normal. No se observa alteraciones parietales de aorta ascendente ni arco aórtico; troncos supraaórticos de origen convencional, permeables. Placas de ateroma parcialmente calcificadas aorticas. Los diámetros de la aorta son: - Anillo: 23 x 18 mm. - Región sinusal: 26 x 27 x 28 mm. - Unión sinotubular: 28 x 29 mm. - Aorta ascendente tubular: 35 x 34 mm. - Arco aórtico: 28 x 31 mm. - Aorta descendente proximal: 31 x 35 mm - Unión toracoabdominal: 30 x 25 mm. Persiste flap de disección, que delimita una falsa luz completamente permeable, el rasgo se extiende desde el istmo aórtico hasta el segmento abdominal infrarenal, sin cambios en la extensión respecto a examen previo. El diámetro máximo del segmento comprometido por disección se encuentra en la aorta descendente torácica proximal y es de 33 mm, lo que representa estabilidad con respecto a estudio previo. El tronco celíaco, arteria mesentérica superior, arteria renal derecha y mesentérica inferior se originan de la luz verdadera. La arteria renal izquierda se origina desde la falsa luz, no hay evidencia de disección en las principales ramas de la aorta, estas presentan buen flujo y no se observan signos de mal perfusión visceral. No hay compresión significativa de la luz verdadera. La disección presenta algunos puntos de reentrada, que tampoco han variado. Arterias coronarias de origen convencional, permeables en segmento proximal, con calcificaciones en ramas DA y circunfleja. Tráquea y bronquios principales permeables. Nódulos pulmonares sólidos derechos, de bordes bien definidos y contornos lisos (todos ellos de hasta 4 mm) en los segmentos anterior del lóbulo superior, lateral del lóbulo medio y basal anterior del lóbulo inferior (imagen 110, 176, 183), con estabilidad con respecto a su tamaño. Nódulo de 7 mm sólido en el segmento basal lateral del lóbulo inferior derecho (imagen 235), también sin cambios. Algunos nódulos pulmonares calcificados bilaterales benignos. No han aparecido nuevos nódulos. No se observa linfonodos mediastínicos aumentados de tamaño, algunos de ellos calcificados. No se observa lesiones óseas traumáticas ni infiltrativas. Calcificaciones en la glándula mamaria derecha.

Impresión:
Control de disección aórtica tipo B crónica, sin variaciones significativas respecto a estudio previo. Nódulos pulmonares sólidos derechos, sin cambios. Ateromatosis cálcica aortocoronaria.